TC de tórax

Hallazgos:
Adecuada permeabilidad de arterias pulmonares hasta sus ramas secundarias. Arteria pulmonar y sus ramas lobares y segmentarias permeables, de calibre y trayecto conservados, sin imágenes intraluminales sugerentes de trombos. La arteria mide a nivel del tronco principal 2,2 cms Aorta de trayecto y calibre normales Cavidades cardíacas de características habituales. No observo linfonodos mediastínicos aumentados de tamaño. Tráquea y bronquios principales permeables. Banda atelectásica el segmento lateral del lóbulo basal izquierdo, Resto de los pulmones no presentan nódulos ni focos de condensación. No se observa derrame pleural.

Impresión:
Exámen sin signos actuales de TEP hasta ramas segmentarias.